Descripción de hallazgos:
Se compara con tomografía computada previa del 19 de enero y 16 de febrero del 2017. La lesión quística del lóbulo medio no presenta cambios. Los nódulos sólidos del lóbulo inferior derecho, el nódulo del LSI y una lesión ovalada periférica del LSD se han cavitado completamente, transformándose en formaciones quísticas de paredes discretamente irregulares, (imagen 209 - 211- 40-76 respectivamente). Sus diámetros no han disminuido permanece estable. No se observa aparición de nuevo nódulo pulmonar Cambios postquirúrgicos en ambos pulmones (antecedente de metástasectomía), sin cambios. No se observa linfonodos mediastínicos aumentados de tamaño. Corazón de tamaño normal. Pericardio fino. No se observa derrame pleural.

Impresión diagnóstica:
Control CA de recto etapa IV. Cavitación de las metástasis pulmonares.